Descripción de hallazgos:
Examen técnicamente adecuado, con buena opacificación de la arteria pulmonar y sus ramas. Artefacto de movimiento respiratorio de las bases pulmonares. No se observan defectos de llene en el árbol arterial pulmonar compatibles con trombos. Tronco de la arteria pulmonar de 27 mm de diámetro. Cardiomegalia con relación VD/VI < 1. Leve ateromatosis cálcica del cayado y aorta descendente además del origen del tronco braquiocefálico derecho. El resto de los vasos supraaórticos sin alteraciones. No se observan linfonodos mediastínicos aumentados de tamaño. Superficies pleurales y pericardio sin alteraciones. Árbol traqueo-bronquial principal permeable. Pulmones hipoinsuflados, sin imágenes de condensación. En segmento apical del lóbulo superior derecho se identifica un nódulo sólido adyacente a una cavidad aérea alargada, de márgenes espiculados que mide 11 mm de largo y 5 mm de espesor (imagen 28). En el mismo segmento se identifica otro nódulo sólido de 5 mm (imagen 50). En el segmento posterior del lóbulo inferior izquierdo se observa otro nódulo sólido de 4 mm (imagen 173). Esqueleto torácico sin lesiones recientes, fractura aspecto consolidada del cuerpo del esternón. Incidentalmente se aprecia parcialmente fractura impactada del húmero izquierdo, conocida. Los segmentos abdominales visibles identifican lesiones quísticas hepáticas.

Impresión:
Examen sin evidencias de tromboembolismo pulmonar. Nódulos pulmonares, aquel ubicado en el lóbulo superior derecho de mayor índice de sospecha, se sugiere controlar en 3 meses. Cardiomegalia. Leve ateromatosis cálcica aórtica.